TOMOGRAFÍA COMPUTADA DE TÓRAX

HALLAZGOS:
Los pequeños nódulos pulmonares visibles en tomografía computada previa no presentan cambios en su morfología ni tamaño, uno de ellos se ubica en la língula, mide 4 mm, otro en segmento anterior del lóbulo superior izquierdo y mide 5 mm. Se aprecia otro nódulo pequeño en la língula no mayor de 2 mm. No se observan focos de condensación. Grandes vasos de configuración y calibre conservado. Corazón de tamaño normal. Glándulas suprarrenales normales.

IMPRESIÓN DIAGNÓSTICA:
Nódulos pulmonares izquierdos sin cambios al comparar con estudio previo. Se sugiere mantener en control.